Hallazgos:
Árbol tráqueo-bronquial principal permeable. Pulmones bien insuflados, sin imágenes de condensación ni nódulos mayores de 4 mm. Atelectasias subsegmentarias bibasales, en lóbulo medio y língula. No se observa derrame pleural. No se observa linfonodos mediastínicos aumentados de tamaño. Corazón de tamaño normal. Calcificaciones en arterias coronarias. Grandes vasos mediastínicos de trayecto y calibre normal. Calcificaciones en aorta y en vasos arteriales supraaórticos. La evaluación en ventana ósea no evidencia presencia de fracturas. Espondilosis y cambios degenerativos interapofisiarios de la columna dorsal. En abdomen superior se ve leve ectasia pielica derecha.

Impresión:
Ateromatosis aórtica, de vasos arteriales supraaórticos y coronarios. Atelectasias subsegmentarias según lo descrito. Fenómenos degenerativos vertebrales dorsales.